Hallazgos: Enfisema centrolobulillar y paraseptal en ambos lóbulos superiores En el segmento lingular superior se identifica dos nódulos de aproximadamente 4 mm. , sin cambios. Cavidades cardíacas de tamaño normal. No se identifica derrame pericárdico. Estructuras mediastínicas de configuración normal. No se identifica linfoadenopatías. No se observa derrame pleural ni neumotórax. En cortes abdominales inferiores se identifica un nódulo de 2 cm en la glándula suprarrenal izquierda, sin cambios con respecto a examen previo.
Impresión diagnóstica: Pequeños nodulos pulmonares de naturaleza indeterminada, estables en tamaño. Nódulo suprarrenal izquierdo, estable en tamaño.